Informe de TC de tórax

Hallazgos:
Válvula aórtica de morfología tricúspide con calcificación moderada de los velos y el anillo valvular, así como la fibrosa mitroaórtica. Los diámetros de la raíz aórtica son: Anillo: 27,7 mm. Senos de Valsalva: 34,7 mm. Unión sino-tubular: 26,3 mm. Aorta ascendente 31,8 mm. Arterias coronarias de origen con calcificación severa de los tres vasos. Arco aórtico presenta origen conjunto del tronco arterial braquio-cefálico y la carótida común izquierda, los segmentos proximales de ambas arterias subclavias, carótidas comunes y la vertebral izquierda son permeables. Hay una placa parcialmente calcificada en el origen de la vertebral derecha que produce oclusión en un corto segmento, posteriormente el bazo se ve representado probablemente por flujo reverso. Algunos ganglios parcialmente calcificados en mediastino, paratraqueales y en ambos hilios pulmonares. Corazón aumentado de tamaño. Pulmones poco insuflados con atelectasia pasiva basal posterior en los lóbulos inferiores. Derrame pleural bilateral de leve cuantía. Leve enfisema en lóbulos superiores. Tronco de la arteria pulmonar dilatado hasta 35 mm, con ramas proximales permeables a ambos lados.

Impresión diagnóstica:
Control de estenosis aórtica severa, ateromatosis coronaria. Ateromatosis del arco aórtico con oclusión proximal de la vertebral derecha, y permeabilidad del resto de los troncos supraaórticos. Ganglios mediastínicos calcificados e hiliares bilaterales. Signos de hipertensión pulmonar.